TOMOGRAFÍA COMPUTADA DE TÓRAX

HALLAZGOS:
Artefacto de movimiento respiratorio y adquisición en espiración. Vía aérea principal permeable, con algunas secreciones en el lumen de la tráquea. Persisten áreas de relleno alveolar bilaterales de distribución en parche y opacidades en vidrio esmerilado, que no han variado significativamente respecto a examen previo. Leve disminución del engrosamiento septal del pulmón derecho. No se observa neumotórax. Derrame pleural derecho leve sin variaciones. Estructuras del mediastino y vasculares pulmonares sin variaciones.

IMPRESIÓN:
Opacidades de relleno alveolar y en vidrio esmerilado pulmonares bilaterales sin cambios. Leve derrame pleural derecho. Resto del estudio sin variaciones significativas.